Tomografía computada de tórax
Descripción de hallazgos: El árbol traqueo bronquial principal se observa permeable. Tubo endotraqueal bien situado. Se observa sonda nasoenteral posicionada en lumen esofágico con extremo distal en estómago. No observo linfonodos mediastínicos aumentados de tamaño. Calcificaciones parietales en arco aórtico. Corazón aumentado de tamaño. Se observan protésis mitral y tricúspidea. Electrodo epicárdico que contacta la pared inferior del ventrículo derecho. Se observa gran derrame pericárdico, espontáneamente hiperdenso, compatible con contenido hemático, que compromete fundamentalmente la cara inferior y posterior del corazón. A nivel del seno oblicuo adquiere una forma biconvexa y comprime parcialmente la aurícula izquierda. Focos de condensación en segmentos basales de lóbulos inferiores. Derrame pleural bilateral de moderada cuantía mayor a derecha. Alambres de sutura esternal. Enfisema subcutáneo izquierdo.
Impresión: Extenso hemopericardio, con las características mencionadas y moderado derrame pleural bilateral